TOMOGRAFÍA COMPUTADA DE TÓRAX
HALLAZGOS: Se obtuvo realce adecuado de las arterias pulmonares en tercios superior y medio, y realce moderado en tercio inferior. Tronco de arteria pulmonar de calibre conservado y permeable, igual que sus ramas derecha e izquierda, los cuales se observan permeables hasta sus ramas segmentarias, sin imágenes endoluminales sugerentes de trombos. Tráquea y bronquios principales de calibre conservado. Aorta y ramas supra-aórticas de calibre conservado y permeables, con algunas placas de ateromatosis cálcica no oclusivas. Cavidades cardíacas aumentadas de tamaño en forma difusa. Se observa calcificaciones lineales del anillo mitral, y una masa calcificada de 28 mm de diámetro en su aspecto inferior. Placas de ateromatosis calcica en arterias coronarias. Nódulos en vidrio esmerilado difusos en el parénquima pulmonar, asociado a nódulos intralobulillares basales bilaterales que pudiera corresponder a edema u origen infeccioso. Pequeñas opacidades de relleno alveolar en el segmento posterior del lobulo superior derecho. Leve engrosamiento pleural basal derecho. No se observa derrame pleural ni neumotórax.
IMPRESIÓN: Examen negativo para tromboembolismo pulmonar. Nódulos en vidrio esmerilado difusos bilaterales que pueden ser de origen infeccioso o corresponder a edema. Focos de condensación en lobulo superior derecho. Calcificación caseosa de la válvula mitral. Cardiomegalia difusa. Ateromatosis calcica de arterias coronarias. Engrosamiento pleural derecho inespecífico.